INFORME DE TC DE TÓRAX

HALLAZGOS:
Árbol tráqueo bronquial principal permeable. Pulmones adecuadamente insuflados. No se observa signos de condensación ni nódulos pulmonares mayores a 4 mm. Pequeños quistes del espacio aéreo en el pulmón izquierdo de hasta 16 mm Superficies pleurales y pericardio sin alteraciones. Corazón de tamaño normal. Principales vasos mediastínicos de trayecto y calibre normales. No se identifican linfonodos mediastínicos aumentados de tamaño. Esqueleto torácico sin evidencias de lesiones óseas traumáticas o infiltrativas.

IMPRESIÓN:
Bocio leve. Pequeños quistes del espacio aéreo a izquierda, inespecíficos.